Informe de TC de tórax

Descripción de hallazgos:
Tubo endotraqueal. Tráquea y bronquios principales permeables, con algunas secreciones. Opacidades parcheadas en vidrio esmerilado en ambos lóbulos superiores, sin variaciones significativas. No se observan focos de condensación pulmonar. Atelectasias subsegmentarias en ambos lóbulos superiores. Moderado derrame pleural bilateral, mayor a derecha, de mayor cuantía que último estudio. Determina atelectasia parcial de ambos lóbulos inferiores. No se identifican defectos de llene del árbol arterial pulmonar, sugerentes de trombos. Tronco de la arteria pulmonar de calibre normal. Corazón aumentado de tamaño expensas de cuatro cámaras, con válvula metálica de reemplazo mitral y aórtica. Calcificaciones coronarias. Grandes vasos mediastínicos de trayecto calibre normales. Ateromatosis aórtica. La pared del esófago presenta un leve mayor grosor que en el estudio previo, denso sin uso de contraste, particularmente en la mitad inferior pero sin evidencia de sangramiento activo. El lumen gástrico no presenta contenido hemático. No se observan signos sugerentes de perforación. Persiste la presencia de gas, pero no puedo definir si ocupa sólo el lumen entre los pliegues longitudinales o también la pared. No se identifican linfonodos mediastínicos ni hiliares mayores de 10 mm. Osteopenia asociada a múltiples fracturas por aplastamiento de los cuerpos vertebrales T4 T6 T7 T8 y T11, fracturas costales y apófisis transversas, sin cambios. Marcapasos a izquierda con extremo distal en región apical del VD, sin cambios. Catéter venoso a izquierda con extremo distal en vena cava superior.

Impresión diagnóstica:
Hallazgos que sugieren mayor extensión del hematoma esofágico, sin signos de sangramiento activo o perforación actual. Moderado derrame pleural bilateral, mayor que en el último estudio. Opacidades en vidrio esmerilado bilaterales, sin cambios. Resto sin variaciones significativas que consignar.